DESCRIPCIÓN DE HALLAZGOS:
Examen limitado por abundante artefacto de movimiento respiratorio. En estas condiciones el árbol tráqueo bronquial impresiona permeable. Aumento de tamaño cardíaco en forma global. Trombo en la orejuela de la aurícula izquierda de 17 mm. Se observa leve derrame pericárdico con bolsillo mayor de 7 mm. Aorta y troncos supra-aórticos principales de calibre conservado. Se observa ateromatosis cálcica de la aorta. Calcificaciones a nivel del plano del válvula aórtica y mitral. Múltiples linfonodos mediastínicos no mayores de 10 mm. Condensación con disminución de volumen a nivel del segmento basal posterior y lateral del lóbulo inferior izquierdo y pequeño foco de condensación basal posterior derecho. Leve derrame pleural a izquierda y laminar a derecha. El examen en ventana ósea no evidencia alteraciones relevantes que consignar. Imagen densa en el interior de la vesícula biliar de 7 mm. de diámetro compatible con litiasis. Nódulo suprarrenal izquierdo de 10 mm. de diámetro, con 2 UH en fase sin contraste.

IMPRESIÓN:
Leve derrame pleural izquierdo. Condensación con disminución de volumen en la base izquierda asociada al derrame. Pequeña condensación atelectásica basal derecha. Leve derrame pericárdico. Cardiomegalia. Trombo auricular izquierdo. Colelitiasis. Nódulo suprarrenal izquierdo con características de adenoma. Ateromatosis cálcica de la aorta. Valvulopatía aórtica.